Tomografía computada de tórax

Descripción de hallazgos:
Árbol tráqueo-bronquial principal permeable. Grandes vasos mediastínicos de trayecto y calibre normal. Pulmones bien insuflados, sin imágenes de condensación. En el segmento superior del LII se observa un nódulo de 5 mm. No se observa otros nodulos pulmonares mayores de 3 mm. No se observa derrame pleural. No se observa linfonodos mediastínicos aumentados de tamaño. Corazón de tamaño normal. No se observa lesión ósea.

Impresión:
Nódulo en LII de aspecto indeterminado.